TOMOGRAFÍA COMPUTADA DE TÓRAX

HALLAZGOS:
Patrón de atenuación en vidrio esmerilado parchado de distribución al azar, asociado a focos de ocupación del espacio aéreo en los lóbulos inferiores de distribución peribroncovascular y perilobulillar. Disminución de volumen de los lóbulos inferiores. Nódulos pequeños izquierdos, poligonales, de 4, 5 y 5 mm, en imagen 85, 121 y 123 respectivamente. Superficies pleurales y pericardio sin alteraciones. Corazón de tamaño en rangos normales. No se observa derrame pericárdico. Grandes vasos mediastínicos de trayecto y calibre normales. No se observa linfonodos mediastínicos aumentados de tamaño. Espondilosis con puentes óseos de T8 a T10. Calcificación intrarraquidea extramedular a nivel de T11. Leve dilatación del esófago.

IMPRESIÓN DIAGNÓSTICA:
Enfermedad pulmonar difusa caracterizada por vidrio esmerilado y focos de condensación de distribución peribroncovascular tipo NSIP/COP . Considerar la posibilidad de compromiso pulmonar asociado a Enfermedad del tejido conectivo